Informe de TC de tórax
Descripción de hallazgos: Examen técnicamente adecuado, con buena opacificación de la arteria pulmonar y sus ramas. No se observan defectos de llene en el árbol arterial pulmonar compatibles con trombos. Tronco de la arteria pulmonar de 22 mm de diámetro. Cámaras cardiacas de tamaño conservado, con relación VD/VI < 1. Grandes vasos mediastínicos de calibre conservado. No se observan linfonodos mediastínicos aumentados de tamaño. Superficies pleurales y pericardio sin alteraciones. Árbol traqueo-bronquial principal permeable. Pequeñas imágenes aéreas en el aspecto posterolateral derecho de la tráquea, que impresionan corresponder a traqueoceles. Pulmones sin imágenes de condensación ni nódulos sospechosos. Esqueleto torácico sin lesiones infiltrativas Cambios postquirúrgicos caracterizados por clips en mediastino anterior y alambres de cerclaje esternal sin fracturas. En cortes visibles del abdomen se identifican escasos divertículos en colon, sin signos de complicación.
Impresión diagnóstica: Examen sin evidencias de tromboembolismo pulmonar.